INFORME DE TC DE TÓRAX
ANTECEDENTES CLÍNICOS: Shock séptico de foco desconocido. Daño hepático crónico. Se compara con tomografía del 13 de noviembre.
HALLAZGOS: Tubo de traqueostomía bien posicionado. Engrosamiento bronquial de predominio basal bilateral. Algunos focos de relleno alveolar de distribución peribronquial en el pulmón izquierdo, y focos de condensación en el lóbulo medio y el lóbulo inferior derecho, esta última de mayor tamaño, con broncograma aéreo, sin evidencia de necrosis. Al comparar con estudio previo no se observan cambios significativos en la extensión de dos focos de condensación. Moderado derrame pleural bilateral, loculado en la cisura mayor en el lado derecho, similar al estudio anterior. Aorta y arteria pulmonar de calibre conservado. Placas de calcio la pared aórtica y arterias coronarias. Vía venosa con extremo en vena cava superior. Corazón de tamaño normal. No se observan adenopatías hiliares o mediastínicas. Circulación colateral periesofágica. Cambios degenerativos de columna dorsal.
IMPRESIÓN: Focos de condensación pulmonar bilateral mayor a derecha, sin cambios significativos con respecto estudio anterior. Derrame pleural bilateral moderado, loculado en la cisura mayor en el lado derecho, también sin variaciones significativas.